Hallazgos:
Árbol traqueo-bronquial principal permeable. Extenso foco de condensación en el segmento anterior del lóbulo superior izquierdo, con algunas imágenes quísticas en su interior y niveles hidroaéreos, asociado a algunos focos de relleno alveolar y en vidrio esmerilado bilaterales de distribución peribroncovascular y periférica. Destaca engrosamiento de las paredes bronquiales y bronquiecstasias bilaterales, asociado a algunas imágenes quísticas en el parénquima pulmonar. Superficies pleurales y pericardio sin alteraciones. Corazón de tamaño normal. Grandes vasos mediastínicos de trayecto y calibre normales. Adenopatías mediastínicas pretraqueales, subcarinales y subaórticas de hasta 12 mm en su eje menor. Se identifican además adenopatías axilares, cervicales y supraclaviculares bilaterales. Esqueleto torácico sin lesiones traumáticas ni infiltrativas evidentes.

Impresión:
Los hallazgos descritos en el lóbulo superior izquierdo, podrían estar en contexto de neumonía necrotizante. Se sugiere controlar. Bronquiectasias y quistes pulmonares bilaterales. Adenopatías mediastínicas, axilares y cervicales, que pueden estar en contexto de diagnostico de referencia.